Tomografía computada de tórax
Hallazgos: Árbol tráqueo-bronquial principal permeable. Disminución de densidad, tamaño y definición de las opacidades focales descritas previamente en el segmento superior del lóbulo inferior izquierdo y del lóbulo medio. No se observan nódulos mayores a 4 mm. No se observa imágenes de condensación. Finas opacidades lineales y reticulares periféricas bibasales menos definidas que en estudio previo, algo mayores a izquierda. Superficies pleurales y pericardio sin alteraciones. Silueta cardíaca de tamaño normal. Grandes vasos mediastínicos de trayecto y calibre normales. Reservorio de quimioterapia sobre pectoral derecho con catéter cuyo extremo distal se encuentra en aurícula derecha. No se observa linfonodos mediastínicos de tamaño aumentado. Espondilosis dorsal. Esqueleto torácico sin lesiones traumáticas ni destructivas. Tenues imágenes escleróticas en arcos costales izquierdos, sin cambios, inespecíficas. Pequeños nódulos hipodensos de la glándula tiroides, sin cambios.
Impresión: Disminución de las opacidades pulmonares de LII y LM. Escasos cambios fibróticos pulmonares bilaterales.